Tomografía computada de tórax
Hallazgos: Árbol traqueo bronquial principal permeable. No se observa focos de condensación. No se identifica nódulos mayores a 5 mm. Superficies pleurales y pericardio sin alteraciones. Corazón de tamaño normal. Grandes vasos mediastínicos de trayecto y calibre conservado. No se identifica linfonodos aumentadas de tamaño. No se aprecia lesiones óseas traumáticas ni destructivas evidentes. Pequeña hernia hiatal por deslizamiento. Reservorio de quimioterapia en región pectoral izquierda, con catéter con extremo distal en vena cava superior.
Impresión: Examen sin evidencias de diseminación en el tórax.